Tomografía computada de tórax
Descripción de hallazgos: 1. Aorta torácica: Aorta ascendente y arco aórtico permeables, con placas ateromatosas parcialmente calcificadas. Parte innominada y la carótida izquierda presentan calibre conservado con placas ateromatosas. Origen independiente lateral izquierda del arco, estenosis severa. Cálcica su origen. Arteria subclavia izquierda presenta estenosis severa por placas cálcicas en su origen con buena representación del trayecto distal. Aorta descendente múltiples placas ateromatosas parcialmente calcificadas de superficie marcadamente irregular, ulcerada. 1.2 Mediciones raíz y aorta ascendente 1.2.1 Anillo valvular aórtico protésico Prótesis biológica Medidas: Anillo protésico en posición anular, con diámetro interno de 18 x 17 mm. Elementos valvulares engrosados, no calcificados Perímetro 52 mm Área de anillo 223 mm² 1.2.2 Raíz aortica y aorta ascendente Calcificación grado 2. Medidas: Senos de Valsalva: 30 mm de ancho por 10 mm de alto. Unión sino-tubular: 27.1 x 20.6 mm. Diámetro máximo aorta ascendente 32 mm. Altura CI - anillo: 12.5 mm Altura CD-anillo: 12.2 mm Distancia del "anillo virtual " a la coronaria derecha: 7 mm. Distancia del "anillo virtual " a la corona izquierda: 3,9 mm. 2. Ventrículo izquierdo: Diámetro en sístole: 28.4 mm. Diámetro en diástole: 52.7 mm. Grosor de pared: 9.8 mm. Tabique interventricular: 14.6 mm. Válvula mitral con calcificaciones gruesas del anillo en casi la totalidad de su diámetro, con valvas engrosadas, la posterior de movilidad disminuida. 3. Aurícula izquierda: Área: 34.5 cm2. Se observa extensa ateromatosis de las arterias coronarias, con puentes permeables mamario interno izquierdo con la arteria descendente anterior y aortocoronario para marginal de la coronaria izquierda. Cardiomegalia. Marcapaso bicameral en la región pectoral izquierda, con electrodos continuos, sus extremos en aurícula y ventrículo derechos. 1.4 ANGULO MEJOR PROYECCION DE TRABAJO LAO 1° CRA 14° 2. Aorta Abdominal: Aorta y sus ramas viscerales permeables, con marcada ateromatosis mixta predominantente calcificada. La arteria gástrica derecha nace directamente de la aorta. Arteria mesentérica superior con placas de ateroma mixtas, predominantemente calcificadas en su segmento proximal y medio que no determinan estenosis significativa. Arteria renales con placas calcificadas en su origen que determina estenosis de un 50% a izquierda, con adecuada representación hacia distal. 3. Arterias Subclavias: DERECHO IZQUIERDO Diam min Calcio Tortuosidad Diam min Calcio Tortuosidad Ostium subclavia 6.4 mm 2 0 2 mm 3 0 Subclavia 5.7 mm 2 2 4 mm 3 0 4. Ejes Iliofemorales: Ilíaca externa derecha presenta placas calcificadas que determina una estenosis severa Arterias femorales superficiales de trayecto conservado, la izquierda con placas de ateroma parcialmente calcificadas que no determina estenosis significativa, en la izquierda se observa parcialmente un stent. DERECHO IZQUIERDO Diam min Calcio Tortuosidad Diam min Calcio Tortuosidad Iliaca común 5.5 mm 3 6.2 mm 3 1 Iliaca externa 2 mm 2 5.5 mm 2 1 Femoral común 3.4 mm 2 5.8 mm 2 1 DEFINICIONES Grado calcificación: 0=ausente, 1=leve, 2=moderado, 3=severo (anillo concéntrico). 5. Otros hallazgos: Vía aérea principal permeable con engrosamiento de la pared bronquial. Leve enfisema centrolobulillar y paraseptal. Leve derrame pleural derecho, asociado a atelectasia parcial del lóbulo inferior ipsilateral. Banda atelectásica lingular. Opacidad pulmonar de forma irregular alargada, de 7 mm en LII (imagen 197). Adenopatías paratraqueal y retrocurales, de hasta 11 mm. Alambres de esternotomía continuos. Hernia hiatal por deslizamiento. Colecistolitiasis. Cicatrices renales corticales bilaterales. Quiste simple de 24 mm en el tercio medio del riñón izquierdo. Divertículos de colon sin signos de complicación. Prótesis total de cadera derecha. Cambios degenerativos multisegmentarios de predominio lumbosacro.
Impresión diagnóstica: Estenosis severa del origen de la ilíaca externa derecha. Acceso vascular iliofemoral izquierdo de amplitud límite. Enfermedad ateromatosa aortocoronaria con enfermedad severa de tres vasos y doble by-pass permeables Calcificación severa del anillo mitral. Leve derrame pleural derecho. Colecistolitiasis. Opacidad pulmonar nodular del lóbulo inferior izquierdo, que sugiere controlar.